TC DE TÓRAX
HALLAZGOS: Árbol tráqueo bronquial principal permeable, se observa una pequeña saliente de perfil en el margen derecho de la tráquea y secreciones traqueales. Atelectasias bibasales y bandas atelectásicas bilaterales. Algunos nódulos pulmonares, el mayor de 4mm (imagen 66). Moderado derrame pleural bilateral, algo mayor a izquierda, con densidad de líquido y con superficies pleurales lisas. Leve derrame pericárdico. Corazón de tamaño normal. Grandes vasos mediastínicos de calibre normal. Aorta y troncos supra aórticos con múltiples placas ateromatosas mixtas de superficies irregulares en aorta descendente. Calcificaciones de arterias coronarias. No se observan linfonodos mediastínicos aumentados de tamaño. Acuñamiento de cuerpos vertebrales D3 y D6.
IMPRESIÓN: Moderado derrame pleural bilateral asociado a atelectasias. Nódulos pulmonares bilaterales de aspecto inespecífico. Leve derrame pericárdico. Ateromatosis aórtica y de troncos supra aórticos y coronaria. Acuñamientos de cuerpos vertebrales D3 y D6.